INFORME DE TC DE TÓRAX
HALLAZGOS: Neumonectomía izquierda. Hiperinsuflación compensatoria del pulmon derecho. Presenta algunos nódulos pequeños calcificados, de aspecto residual. Sin embargo, se observa tambien algunas densidades centrolobulillares no calcificadas en el lobulo superior, cuyo significado patológico (lesiones activas o inactivas) no es posible precisar. Cambios post quirúrgicos en la pared costal izquierda. Las estructuras mediastínicas se observan desplazadas hacia la izquierda.. Abundantes placas calcificadas de las paredes aórticas. No se observan linfonodos mediastínicos aumentados de tamaño.